TC de tórax
Hallazgos: Árbol traqueo-bronquial permeable. No se observa imágenes de condensación. Pequeño nódulo de 2,5 mm en el segmento anterior del lóbulo superior izquierdo (imagen 53). Superficies pleurales y pericárdica sin alteraciones. Corazón de tamaño normal. Calcificación de las paredes de las arterias coronarias. Grandes vasos mediastínicos de trayecto y calibre normal. Fina calcificación de la raíz aórtica. No se observa linfonodos mediastínicos mayores a 10 mm. Esqueleto sin lesiones infiltrativas. Acuñamiento del cuerpo vertebral L2. Calcificación subdiafragmática derecha intraabdominal de 14 mm, inespecífica.
Impresión diagnóstica: Pequeño nódulo del lóbulo superior izquierdo de naturaleza indeterminada. Ateromatosis cálcica aortocoronaria. Acuñamiento de L2.